Informe de TC de tórax
Descripción de hallazgos: Árbol traqueo-bronquial principal permeable. No se observa focos de condensación. Nódulos sólidos bilaterales pulmonares, tres en el segmento anterior del lóbulo superior derecho de hasta 8 mm (Imágenes 64, 70 y 76) y uno en el segmento lingular de 5 mm (imagen 84 ). Aumento de tamaño de las cámaras cardíacas derechas. No se observa engrosamiento ni derrame pericárdico. Grandes vasos mediastínicos de calibre y trayecto conservados. Ateromatosis coronaria calcificada. No se observa engrosamiento ni derrame pleural. Adenopatías para - esofágicas inferiores y retrocrurales derechas de hasta 10 mm. Resto de los linfonodos mediastínicos o hiliares no presenta aumento de tamaño. Aumento de tamaño difuso de la glándula tiroides, con pequeño nódulo hipodenso a derecha. Lesión osteolítica de aspecto no agresivo en la cabeza humeral derecha de 15 mm. No se observa otras lesiones óseas destructivas en el esqueleto torácico.
Impresión diagnóstica: Nódulos pulmonares sólidos bilaterales, de naturaleza indeterminada. Adenopatías paraesofágicas y retrocrurales derechas, probablemente secundarias. Cardiomegalia, con crecimiento de cámaras derechas. Ateromatosis coronaria.